Tomografía computada de tórax

Hallazgos:
Árbol tráqueo-bronquial principal permeable. Grandes vasos mediastínicos de trayecto y calibre normal. Pulmones sin imágenes de condensación ni nódulos mayores de 3 mm. No se observa derrame pleural. No se observan linfonodos mediastínicos aumentados de tamaño. Corazón de tamaño normal. Reservorio de quimioterapia con extremo en vena cava superior.

Impresión diagnóstica:
Examen sin evidencias de diseminación secundaria en tórax.